TOMOGRAFÍA COMPUTADA DE TÓRAX
DESCRIPCIÓN DE HALLAZGOS: Examen con buena opacificación de la arteria pulmonar y sus ramas. Trombo endoluminal de aspecto agudo de la arteria para los segmentos basales latetal y anteromedial del LII. Tronco de la arteria pulmonar de 26 mm de diámetro. Cámaras cardiacas de tamaño conservado, con relación VD/VI < 1. Grandes vasos mediastínicos sin alteraciones. No observo linfonodos mediastínicos aumentado de tamaño. Superficies pleurales y pericardio sin alteraciones. Escasa cantidad de secreciones traqueales previo a la bifurcación carinal. Resto del árbol traqueo-bronquial principal permeable. Disminución significativa de los focos de condensación y áreas de vidrio esmerilado descritos previamente, en particular se observan algunas áreas de relleno alveolar y nódulos centrolobulillares en segmento anterior del lóbulo superior derecho y lóbulo medio, asociado a focos de condensación-atelectasia bibasales, mayores a derecha. Esqueleto torácico sin lesiones traumáticas ni infiltrativas evidentes. Sonda enteral avanzada al estómago. Clips quirúrgicos en lecho vesicular. Aumento de calibre de la vía biliar extrahepática de hasta 15 mm, de factor obstructivo no evidente, sin cambios respecto a estudio anterior.
IMPRESIÓN: Tromboembolismo pulmonar agudo segmentario en lóbulo inferior izquierdo, sin signos de sobrecarga del ventrículo derecho. Significativa reducción del tamaño y número de los focos de condensación en comparación a estudio previo.